TC de tórax

Antecedentes clínicos de LCFA Hallazgos. Tráquea y bronquios de calibre normal, permeables. Enfisema pulmonar centrolobulillar y paraseptal moderado que predomina en ambos lóbulos superiores. Bandas pleuroparenquimatosas en lóbulo superior derecho de carácter cicatricial. Discreto rellene bronquiolar distal en apices pulmonares y algunos algunos tapones mucosos mayor a derecha. No se identifican áreas de condensación. Nódulo parcialmente calcificado de 5 mm del lóbulo superior izquierdo (imagen 106). Nódulo parcialmente calcificado de 4 mm en lóbulo inferior derecho que probablemente correspondan a granuloma. No se identifica derrame pleural. Corazón de tamaño normal. Arteria pulmonar de calibre conservado. Aorta de calibre y trayecto normal, con placas de ateroma calcificadas en las paredes. Calcificación en arterias coronarias. Tronco vasculares supraaórticos de calibre normal, con calcificaciones en origen. No se identifican adenopatías en mediastino. Esófago no dilatado. No se observan lesiones óseas destructivas. Cambio degenerativo de columna dorsal.

Impresión:
Moderado enfisema pulmonar bilateral. Rellene bronquiolar distal en ambos lóbulos superiores, que probablemente corresponda a enfermedad de la vía aérea pequeña. Nódulo indeterminado en el lóbulo superior izquierdo. Ateromatosis aortocoronaria y de troncos vasculares supraórticos.